TC de tórax

Hallazgos:
Tubo endotraqueal a 30 mm de la carina. Árbol traqueo bronquial principal permeable. No se identifica focos de condensación. Atelectasia casi completa de los lóbulos inferiores y subsegmentarias posteriores de los lóbulos superiores. Nódulos de 3 mm en el segmento apical del lóbulo superior derecho, de 2 mm en el segmento posterior del lóbulo superior derecho y de 4 mm en el segmento medial del lóbulo medio. Nódulo de base pleural y forma poligonal de 6 mm en el lóbulo medio, probablemente corresponda a un linfonodo. Leve enfisema centrolobulillar y paraseptal. Leve derrame pleural bilateral, algo mayor a izquierda. Pericardio sin alteraciones. Corazón de tamaño normal. Calcificaciones de válvula aórtica. Grandes vasos mediastínicos de calibre y trayecto habituales, permeables. Ateromatosis cálcica de vasos supraaórticos, aorta y coronarias. No se identifica linfonodos mediastínicos mayores de 10 mm. Esqueleto torácico sin lesiones infiltrativas. Catéteres venosos yugulares bilaterales con extremo distal en vena cava superior. Sonda enteral con extremo distal en cuerpo gástrico. Nódulos tiroideos bilaterales de hasta 6 mm.

Impresión diagnóstica:
Atelectasia de lóbulos inferiores y subsegmentarias de lóbulos superiores. Leve derrame pleural bilateral. Leve enfisema pulmonar. Pequeños nódulos pulmonares derechos de naturaleza indeterminada. Ateromatosis aórtica, coronaria y de vasos supraaórticos. Nódulos tiroideos.